INFORME DE TC DE TÓRAX
ANTECEDENTES CLÍNICOS: Compromiso de conciencia en estudio. Se compara con tomografía de diciembre de 2016
HALLAZGOS: Persiste una atelectasia importante del lóbulo superior derecho, con leve dilatación bronquial asociada. Persiste también un engrosamiento pleural derecho moderado con calcificaciones de aspecto secuelar, mayor hacia posterior con atelectasia pulmonar adyacente que compromete principalmente al lóbulo inferior. En la región basal derecha se observa dilatación bronquial e impactación mucosa de la vía aérea. Granuloma calcificado en lóbulo superior izquierdo. En el lóbulo inferior izquierdo se observa leve disminución de densidad y el calibre vascular que sugiere cambios obstructivos de la vía aérea distal. Enfisema pulmonar de predominio centrolobulillar en las regiones superiores. Las arterias segmentarias especialmente en las regiones superiores se observan de mayor calibre que el bronquio acompañante. No se observa derrame pleural. Aorta torácica de trayecto y calibre conservado. Placas de calcio la pared aórtica y arterias coronarias. Corazón de tamaño normal. No se observan adenopatías hiliares o mediastínicas. Linfonodos cervicales inferiores y axilares normales. Estructura ósea sin lesiones destructivas o infiltrativas.
IMPRESIÓN DIAGNÓSTICA: Imágenes pleuropulmonares derechas de aspecto secuelar. Moderado engrosamiento pleural derecho con atelectasia acompañante en el lóbulo superior e inferior, sin cambios al comparar con estudio previo. Algunas bronquiectasias derechas, sin variaciones. Enfisema pulmonar Aumento de calibre de las arterias pulmonares. Aterosclerosis aórtica y coronaria.